Tomografía computada de tórax

Descripción de hallazgos:
Examen técnicamente adecuado, con buena opacificación del tronco arterial pulmonar y sus ramas. No se identifican defectos de llene en el árbol arterial pulmonar compatible con trombos. El tronco de la arteria pulmonar mide 28 mm de diámetro. Cámaras cardíacas de tamaño conservado, con relación VD/VI < 1. Grandes vasos mediastínicos de trayecto calibre normales. Calcificaciones parietales en el arco aórtico. No se observan linfonodos mediastínicos ni hiliares aumentados de tamaño. Superficie pleural y pericardio sin alteraciones. Tráquea y bronquios principales permeables. Opacidades subpleurales bibasales, posiblemente hipoventilatorio. No se observan focos de condensación pulmonar ni nódulos mayores de 5 mm.

Impresión:
Examen sin evidencia de tromboembolismo pulmonar.